TC de tórax
Hallazgos: Árbol traqueo-bronquial principal permeable. Leve dilatación bronquial cilíndrica en língula y lóbulos inferiores. No se observa imágenes de condensación. No se observa nódulos pulmonares de morfología sospechosa. Pequeño nódulo pulmonar en lóbulo medio parcialmente calcificado, benigno. Banda atelectásica de aspecto crónico en la língula. Superficies pleurales y pericardio sin alteraciones. Corazón de tamaño normal. Grandes vasos mediastínicos de trayecto y calibre normales. Placas de ateroma calcificadas en el arco aórtico, aorta descendente y arterias coronarias. No se observa linfonodos mediastínicos aumentados de tamaño. Esqueleto torácico sin lesiones parecidas. Secuela de fracturas costales anteriores a derecha. Espondilosis dorsal.
Impresión: Ateromatosis aortocoronaria. Bronquiectasias cilíndricas bilaterales.